HALLAZGOS:
Árbol tráqueo-bronquial principal permeable. Grandes vasos mediastínicos de trayecto y calibre normal. Pulmones bien insuflados, sin imágenes de condensación. Nódulos sólidos en segmento posterior del lóbulo superior derecho de 2 mm y paracisural del apicoposterior del lóbulo superior izquierdo de 2 mm No se observa derrame pleural. No se observa linfonodos mediastínicos aumentados de tamaño. Corazón de tamaño normal. Esqueleto torácico sin alteraciones.

IMPRESIÓN:
Pequeños nódulos de naturaleza indeterminada.